Tomografía computada de tórax
Hallazgos: Artefacto por movimiento cardíaco, que degrada la calidad del estudio. Examen con buena opacificación de la arteria pulmonar y sus ramas. Defecto de llene y dilatación compatible con trombo en la arteria lobar inferior derecha, con extensión ramas segmentarias y subsegmentarias basales. Tronco de la arteria pulmonar de 24 mm de diámetro. Cámaras cardiacas de tamaño conservado, con relación VD/VI < 1. Restantes vasos mediastínicos sin alteraciones. Origen común del tronco braquiocefálico derecho y arteria carótida común izquierda, como variante constitucional. No se observan linfonodos mediastínicos aumentados de tamaño. Superficies pleurales y pericardio sin alteraciones. Árbol traqueo-bronquial principal permeable. Arquitectura pulmonar conservada. Atelectasias subsegmentarias bibasales. En el segmento basal posterior del lóbulo inferior derecho se observa una opacidad parenquimatosa en vidrio esmerilado triangular de base pleural, y un nódulo sólido de 3 mm (im 261). Lesión redondeada hipodensa del manubrio esternal, de bordes escleróticos, sin componente de partes blandas, posiblemente no agresiva.
Impresión diagnóstica: Compatible con tromboembolismo pulmonar lobar inferior izquierdo de aspecto agudo, sin signos de sobrecarga ventricular. Imagen parenquimatosa sugerente de pequeño infarto - hemorragia pulmonar basal derecho. Pequeño nódulo pulmonar basal derecho, de naturaleza indeterminada.